Hallazgos:
Examen técnicamente adecuado, con buena opacificación del tronco arterioso pulmonar y sus ramas. Disminución significativa de calibre de arterias segmentarias para los segmentos basales de lóbulos inferiores, especialmente en el lóbulo inferior derecho. El tronco la arteria pulmonar mide 32 mm. Cavidades cardíacas con relación VI/ VD mayor a 1. Leve desviación del septo interventricular a izquierda. En el extremo distal de la vena cava superior, posterior a la orejuela de la aurícula derecha se observa un defecto de llene hipodenso compatible con un trombo. La región superior y medía la vena cava es parcialmente evaluable debido artefactos secundarios al contraste. Disminución de calibre de la vena innominada. Grandes vasos mediastínicos de trayecto normal. Flujo colateral por la vena cava inferior y el sistema ácigos. Pleura y pericardio sin alteraciones. No se observan linfonodos mediastínicos ni hiliares mayores de 10 mm. Tráquea y bronquios principales permeables. No se observan focos de condensación pulmonar. Nódulo pulmonar sólido de 4 mm en el segmento apicoposterior del lóbulo superior izquierdo (imagen 77). No se identifican lesiones óseas traumáticas ni de aspecto agresivo. Defecto de llene en la vena yugular interna derecha compatible con un trombo.

Impresión diagnóstica:
Hallazgos compatibles con tromboembolismo pulmonar crónico. Signos de hipertensión pulmonar. Trombo en la vena yugular interna derecha y en el extremo distal de la vena cava superior. La región media y superior de la vena cava superior no es evaluable.